Informe de TC de tórax

Hallazgos:
Tráquea y bronquios principales permeables. Los nódulos sólidos en los segmentos anterior del LSI (Imagen 86), y posterior del LSD (Imagen 130) no han presentado variaciones significativas. No han aparecido nuevos nódulos pulmonares mayores de 3 mm. No se observan focos de condensación pulmonar. Superficie pleural y pericárdica sin alteraciones. Corazón y grandes vasos mediastínicos de aspecto habitual, sin cambios. Similar grado de ateromatosis aortica y de vasos supraaórticos. No se observan linfonodos mediastínicos, hiliares o axilares mayores aumentados de tamaño. Esqueleto torácico sin lesiones traumáticas ni infiltrativas evidentes. Resto sin variaciones significativas.

Impresión:
Nódulos pulmonares sin cambios.